Informe de TC de tórax

Hallazgos:
Árbol traqueo-bronquial principal permeable. Tenue vidrio esmerilado y opacidades lineales periféricas bilaterales. No se observan bronquiectasias por tracción o panal. No se observa imágenes de condensación, lesiones quísticas ni nódulos mayores de 3 mm. Superficies pleurales y pericardio sin alteraciones. Corazón de tamaño normal. Grandes vasos mediastínicos de trayecto y calibre normales. No se observan linfonodos mediastínicos ni axilares aumentados de tamaño. Esqueleto torácico sin lesiones infiltrativas ni traumáticas evidentes. Pequeña hernia diafragmática posterior izquierda.

Impresión:
Leve reticulado y vidrio esmerilado periférico bilateral que puede corresponder a una enfermedad intersticial inicial.